Informe de TC de tórax

Descripción de hallazgos:
Tráquea y bronquios principales permeables y de calibre normal. No se observan focos de condensación ni nódulos pulmonares. Superficies pleurales normales. Grandes vasos de configuración y calibre conservado. Corazón de tamaño normal. No se observan linfonodos hiliares o mediastínicos aumentados de tamaño. Glándulas suprarrenales normales. Tiroides de tamaño normal. No se observan linfonodos cervicales aumentados de tamaño.

Impresión:
Examen sin hallazgos significativos.